Tomografía computada de tórax

Descripción de hallazgos:
Arteria pulmonar y sus ramas lobares y segmentarias permeables, de calibre y trayecto conservados, sin imágenes intraluminales sugerentes de trombos. Aorta y tronco de arteria pulmonar de trayecto y calibre normales Cavidades cardíacas de tamaño normal. Tráquea y bronquios principales permeables. Aumento de la atenuación del parénquima pulmonar con focos de vidrio esmerilado difuso, parchado. No se observa condensaciones. Atelectasias lineales basales izquierdas No se observa derrame pleural ni neumotorax

Impresión:
Exámen sin signos actuales de TEP hasta ramas segmentarias. Focos en vidrio esmerilado difuso. Considerar dentro de los diagnósticos diferenciales un cuadro infeccioso en evolucion v/s edema alveolar.